INFORME DE TC DE TÓRAX
HALLAZGOS: Árbol traqueo-bronquial principal permeable. Atelectasias subsegmentarias bibasales. Nódulo subpleural de 3 mm en el segmento posterior del LSD, sin cambios (imagen 112). Nódulo sólido de 7 mm en el segmento superior del LID, estable en tamaño (imagen 147). Nódulos sólidos de 6 y 8 mm en el segmento basal lateral del LII, de similar tamaño (imágenes 192 y 196) y dos nódulos de 4 mm en el segmento basal posterior del LII, de leve menor tamaño (antes 5mm) (imágenes 181 y 186). No se observan focos de condensación. Cambios postquirúrgicos en el lóbulo inferior izquierdo. No se identifica derrame pleural ni pericárdico. Pequeña hernia de Bochdalek izquierda. Corazón de tamaño normal. Grandes vasos mediastínicos de trayecto y calibre normales. Linfonodos mediastínicos e hiliares bilaterales de tamaño conservado, sin cambios respecto a estudio previo. Esqueleto torácico sin lesiones traumáticas ni infiltrativas. Mastectomía izquierda.
IMPRESIÓN: Nódulos pulmonares estables.